Hallazgos:
Vía aérea central permeable. Se observan múltiples opacidades en vidrio esmerilado principalmente en el lóbulo superior izquierdo, lóbulo inferior izquierdo y lóbulo inferior derecho, de distribución parcheada. No se observan nódulos de aspecto sospechoso. Superficies pleurales y pericardio sin alteraciones. Corazón de tamaño normal. Grandes vasos mediastínicos de trayecto y calibre normales. No se observan linfonodos mediastínicos aumentados de tamaño. Esqueleto torácico sin lesiones destructivas ni infiltrativas evidentes. En cortes visibles de abdomen se identifica una marcada disminución de la densidad tomográfica del hígado.

Impresión diagnóstica:
Focos de vidrio esmerilado parcheados bilaterales, pueden estar en contexto inflamatorio-infeccioso. En el diagnostico diferencial puede corresponder a una neumonía en organización. Esteatosis hepática.